TC de tórax

Hallazgos:
Examen técnicamente adecuado, con buena opacificación de la arteria pulmonar y de sus ramas. No observo defectos de llene en el árbol arterial pulmonar, compatibles con trombos. El tronco de la arteria pulmonar mide 23 mm de diámetro. Cámaras cardiacas de tamaño conservado, con relación ventrículo derecho, ventrículo izquierdo menor a 1. Grandes vasos mediastínicos sin alteraciones. No se observan linfonodos mediastínicos aumentados de tamaño. Superficies pleurales y pericardio sin alteraciones. Derrame laminar pleural bilateral, mayor a derecha. Secreciones bronquiales que ocupan parte de los segmentos basales y segmento superior del LII Engrosamiento del intersticio de ambos lóbulos inferiores, predominantemente a derecha y asociado a opacidad en vidrio esmerilado del lóbulo inferior derecho, y más escasas basales izquierdas. Pequeña condensación subpleural basal posterior bilateral Esqueleto torácico sin lesiones traumáticas ni infiltrativas actuales.

Impresión:
Examen sin evidencias de trombo embolismo pulmonar actual. Leve engrosamiento del intersticio asociado a opacidades en vidrio esmerilado predominantemente en el lóbulo inferior derecho, de aspecto inflamatorio. ¿Aspiración?